TC DE TÓRAX

HALLAZGOS:
Árbol traqueo-bronquial principal permeable. Engrosamiento bronquial difuso. Pulmones adecuadamente insuflados, sin imágenes de condensación. Pequeño nódulo de 3 mm en el segmento anterior del lóbulo superior derecho (imagen 109). No observo otros nódulos mayores de 3 mm. Leve enfisema pulmonar paraseptal y trazas de enfisema centroacinar, de predominio en lóbulos superiores. En la región apical derecha se observa una bula enfisematosa de 14 mm. No se observa derrame pleural. Pequeños defectos en el aspecto posterior de ambos diafragmas, con leve protrusión de tejido adiposo, sin signos de complicación. Corazón de tamaño normal. Pericardio sin alteraciones Grandes vasos mediastínicos de trayecto y calibre normales. Algunas placas ateromatosas calcificadas en el arco aórtico y en troncos arteriales supraaórticos. No se observan linfonodos mediastínicos aumentados de tamaño. Esqueleto torácico sin lesiones traumáticas ni destructivas evidentes. Cambios degenerativos multisegmentarios de la columna dorsal.

IMPRESIÓN DIAGNÓSTICA:
Leve enfisema pulmonar. Pequeño nódulo pulmonar, inespecífico. Ateromatosis aórtica y de vasos supraaórticos. Pequeños hernias de Bochdalek.